TC de tórax

Descripción de hallazgos:
Árbol traqueo-bronquial principal permeable. Foco de condensación en el segmento lingular del LSI asociado a la presencia de varias imágenes de densidad quística, irregulares y que realzan en anillo con el medio de contraste, compatibles de abscesos en formación. Múltiples focos de condensaciones lobulillares y focos de vidrio esmerilado distribuidos por todo el pulmón izquierdo. A derecha se observan algunos de características similares, el mayor en el segmento basal anterior del LID. Nódulos centrobulillares dispersos en los segmentos basales del LII asociado a opacidades en vidrio esmerilado. No se observa derrame pleural ni neumotórax. Corazón de tamaño normal. Grandes vasos mediastínicos de trayecto y calibre normales. No se observan linfonodos mediastínicos aumentados de tamaño.

Impresión diagnóstica:
Neumonia abscedada izquierda. Múltiples focos de condensación de predominio izquierdo son signos de bronquiolitis de aspecto inflamatorio infeccioso.